Tomografía computada de tórax

Hallazgos:
Árbol traqueo-bronquial principal permeable. Leve enfisema paraseptal en lóbulos superiores. No se observa imágenes de condensación. Pequeños nódulos pulmonares calcificados bilaterales de aspecto benigno. No se observa nódulos de aspecto sospechosos. Corazón de tamaño normal. Pericardio fino. Grandes vasos mediastínicos de trayecto conservado. Tronco de la arteria pulmonar dilaado (37 mm de diámetro), aorta de calibre normal. Ateromatosis cálcica aorto-coronaria y de los vasos supraaórticos. Aorta descendente elongada. Cateter en vena cava inferior, con su extremo distal insinuandose en aurícula derecha. No se observa linfonodos mediastínicos aumentados de tamaño. Linfonodos subaorticos, subaorticos. Pequeña hernia diafragmatica posterior derecha, con contenido adiposo, sin signos de complicación.

Impresión:
Ateromatosis aórtica y coronaria. Enfisema pulmonar leve. Pequeños nodulos pulmonares calcificados de aspecto benigno.